Informe de TC de tórax
Hallazgos: Tráquea y bronquios fuentes permeables. Atelectasia del lóbulo inferior izquierdo, condensación que ocupa fundamentalmente los segmentos basales posterior y lateral, con respeto del anteromedial y superior. El bronquio del lóbulo inferior izquierdo y sus ramas para los segmentos basales se encuentran ocupados por material hipodenso que probablemente corresponden a tapones mucosos. Campo pulmonar derecho hiperinsuflado en forma compensatoria. Pequeño nódulo pulmonar menor de 3mm en los ápices pulmonares, inespecíficos. Corazón desplazado a izquierda de tamaño normal desplazado hacia la izquierda. Ateromatosis aórtica parcialmente calcificada. Grandes vasos mediastínicos de configuración habitual. Linfonodos mediastínicos discretamente aumentados de tamaño en situación mediastino anterior y paratraqueales.
Impresión: Foco de condensación atelectásica en el lóbulo inferior izquierdo. Nódulos pulmonares en ambos lóbulos superiores, de aspecto indeterminado. Linfonodos mediastínicos levemente aumentados de tamaño.